Descripción de hallazgos: Adecuado contraste de la arteria pulmonar y sus ramas.No se observa defectos de llene sugerente de trombos. Tronco arterial pulmonar de calibre normal. Corazón de tamaño normal, no se observa derrame pericárdico. Aorta de calibre normal, con placas de ateroma calcificadas parietales. No se observaron adenopatías. Tampoco derrame pleural. Vía aérea principal permeable. Engrosamiento nodular parcialmente calcificado de la pared de la tráquea, sin estenosis. Atelectasias cicatriciales parciales de los lóbulos superiores. Nódulos calcificados bilaterales, benignos. No se observa focos de condensación ni nódulos de carácter sospechoso. Patrón de atenuación en mosaico pulmonar bilateral, con áreas hipodensas con menor calibre de los vasos, especialmente en la región superior del pulmones. Sin lesiones óseas de carácter destructivo.
Impresión diagnóstica: Sin evidencia tromboembolismo pulmonar. Ateromatosis aórtica. Cambios de aspecto secuelar tuberculoso en los lóbulos superiores y signos de bronquiolitis constrictiva bilateral.